Informe de TC de tórax
Descripción de hallazgos: Tráquea y bronquios fuentes de trayecto y calibre conservado, permeables. No se observan linfonodos mediastínicos, hiliares ni axilares mayores de 10 mm. Tejido tímico remanente en mediastino anterior, en cantidad mayor a lo esperado para la edad. Corazón de tamaño normal. Estructuras vasculares mediastínicas sin alteraciones, salvo algunas placas ateromatosas calcificadas en el arco aortico. No hay derrame pericárdico. Volúmenes pulmonares normales, sin imágenes de condensación, opacidades en vidrio esmerilado ni nódulos. No hay signos de derrame pleural.